TOMOGRAFÍA COMPUTADA DE TÓRAX
HALLAZGOS: Pulmones algo hipoinsuflados. Se identifican múltiples focos en vidrio esmerilado bilaterales no visualizados en examen anterior, mal definidos, de predominio en lóbulos superiores y basales posteriores. Una pequeña imagen nodular en el segmento apical derecho, no presenta cambios respecto a examen anterior. No se observan focos de condensación. Banda atelectásica en el segmento medial del lóbulo medio. Otras bandas atelectásicas basales bilaterales sin cambios respecto a examen previo. Algunas imágenes de engrosamiento reticular periférico bilaterales de aspecto cicatricial. Vía aérea principal permeable. No se observa derrame pleural ni neumotórax. Engrosamiento pleural bilateral posterior de similar magnitud a examen anterior. Las lesiones pleurales nodulares compatibles con plasmocitoma vistas en examen anterior han disminuido significativamente de tamaño, la ubicada al lado izquierdo actualmente mide 7 x 28 mm, al lado derecho se han resuelto identificándose algunas imágenes cicatriciales periféricas. La lesión ubicada en situación paravertebral derecha a nivel el hiato aórtico ha aumentado levemente de tamaño, midiendo actualmente 35 x 16 mm. Grandes vasos de trayecto y calibre conservado. Ateromatosis aórtica y coronaria. Cámaras cardíacas de tamaño normal. /addendum 1/7/2014 Addendum done by: TRP Addendum: Dice: “Múltiples imágenes pulmonares en vidrio esmerilado, la mayoría de aspecto cicatricial. Podrían estar en contexto del diagnóstico de referencia.” Debería decir: “Múltiples imágenes pulmonares en vidrio esmerilado, Podrían estar en contexto de una neumonia por gérmen atípico (P. Jiroveci).” No se observan linfonodos mediastínicos hiliares mayores de 10 mm.
IMPRESIÓN: Múltiples imágenes pulmonares en vidrio esmerilado, la mayoría de aspecto cicatricial. Podrían estar en contexto del diagnóstico de referencia. Nódulos pleurales bilaterales han disminuido de tamaño excepto el paravertebral derecho, que presenta un leve aumento de volumen. Resto del examen sin cambios que consignar.